TC de tórax
Hallazgos: Árbol traqueo bronquial principal permeable. Pulmones sin imágenes de condensación. Bandas atelectásicas en lóbulo medio y lóbulos inferiores. Imagen quística aislada en la periferia del lóbulo inferior derecho, inespecífica. Algunos nódulos pulmonares derechos de hasta 5 mm. Superficies pleurales y pericardio sin alteraciones. Corazón de tamaño normal. Calcificaciones en arterias coronarias. Grandes vasos mediastínicos de trayecto y calibre normales. No se observan linfonodos mediastínicos aumentados de tamaño. Nódulo exofítico de 8 mm renal izquierdo. Pequeños nódulos hipodensos tiroideos bilaterales.
Impresión: Pequeños nódulos pulmonares derechos de naturaleza indeterminada. Ateromatosis coronaria.